Informe de TC de tórax

Hallazgos:
Examen técnicamente adecuado, con buena opacificación de la arteria pulmonar y sus ramas. No se observan defectos de llene en el árbol arterial pulmonar compatibles con trombos. Tronco de la arteria pulmonar de 22 mm de diámetro. Cámaras cardiacas de tamaño conservado, con relación VD/VI < 1. Pericardio sin alteraciones. Grandes vasos mediastínicos sin alteraciones. No se observan linfonodos mediastínicos aumentados de tamaño. Leve derrame pleural bilateral, sin cambios. Árbol traqueo-bronquial principal permeable. Ascenso del hemidiafragma derecho. Pulmones sin imágenes de condensación ni nódulos sospechosos. Bandas atelectásicas bibasales. Moderado enfisema pulmonar centrolobulillar bilateral. Secuela de fractura del quinto arco costal anterior derecho. Catéter yugular derecho con extremo distal en vena cava superior.

Impresión diagnóstica:
Examen sin evidencias de tromboembolismo pulmonar. Leve derrame pleural bilateral, de cambios. Moderado enfisema pulmonar. Resto del estudio sin variaciones.